TC de tórax

Hallazgos:
Árbol tráqueo-bronquial principal permeable. Grandes vasos mediastínicos de trayecto y calibre normal. Pulmones de volumen conservado, sin imágenes sugerentes de enfermedad intersticial. No se observa derrame pleural. No se observa linfonodos mediastínicos aumentados de tamaño. Corazón de tamaño normal. No se observa dilatacion del esófago,.

Impresión:
Sin hallazgos patológicos significativos